TOMOGRAFÍA COMPUTADA DE TÓRAX
HALLAZGOS: Leve derrame pleural bilateral, mayor a izquierda y mayor que en examen previo. Ha aumentado la atelectasia del lóbulo inferior izquierdo. Persiste moderado neumomediastino en la región inferior, adyacente a la unión gastroesofágica, de similar cuantía. Líquido laminar en el mediastino inferior. No se observa colecciones mediastínicas delimitadas en este estudio no contrastado. Leve derrame pericárdico. Sonda enteral avanzada a abdomen. Esófago distendido, con contenido líquido. Resto sin cambios significativos.